Tomografía computada de tórax

Descripción de hallazgos:
Adecuado contraste de la arteria pulmonar y sus ramas, no se identificaron defectos de llenado que sugieran trombos. Tronco de la arteria pulmonar de calibre normal, mide 26 mm. Corazón con dilatación de la aurícula izquierda, adecuada relación entre los ventrículos. No se observa derrame pericárdico. Derrame pleural laminar izquierdo y leve a derecha. Catéter central derecho con extremo distal en AD. Aorta torácica permeable y de calibre normal. Leve dilatación de arterias bronquiales desde el arco aórtico y aorta descendente proximal. Linfonodo de 5 mm paracardíaco derecho, inespecífico. Vía aérea principal permeable. Atelectasias en banda en el segmento anterior del lóbulo superior derecho. Pequeños foco de relleno alveolar periféricos en los segmentos basal posterior del lóbulo inferior derecho y basal lateral del lóbulo inferior izquierdo. No se observa nódulos. Leve engrosamiento septal liso y del intersticio axial. Secuela de fractura del cuerpo del esternón y de arcos costales anteriores izquierdos. Destrucción irregular de la plataforma inferior del cuerpo vertebral de T6 y de la plataforma superior del de T7, con leve componente de partes blandas, que no estaba presente en examen previo. Acuñamiento del cuerpo vertebral T12, sin cambios. Malformación vascular AV en las partes blandas de la región axilar y lateral superior de la pared torácica a izquierda.

Impresión:
Sin evidencias de tromboembolismo pulmonar. Signos de espondilodiscitis dorsal media. Leve derrame pleural derecho y laminar izquierdo. Pequeños focos de relleno alveolar bibasales. Dilatación de aurícula izquierda y algunos signos de edema pulmonar.